Tomografía computada de tórax

Hallazgos:
Tráquea y bronquios principales permeables, de calibre normal. Discreto aumento de grosor de las paredes bronquiales en ambos pulmones. Pulmones bien insuflados. Parénquima pulmonar de estructura normal, sin focos de condensación. Nodulo solido de 3 mm. en el segmento basal lateral del lóbulo inferior izquierdo y otro de similar tamaño en el segmento anterior del lobulo superior derecho. Se observa otros pequeños nodulos perifericos menores de 2 mm en ambos pulmones. No se observa derrame pleural ni neumotórax. Grandes vasos de trayecto normal. La aorta ascendente mide 27 mm. y la descendente 22 mm. El tronco de la arteria pulmonar mide 24 mm. Corazón de tamaño normal. Pericardio sin alteraciones. Linfonodos mediastínicos, hiliares y parietales normales.

Impresión:
Pequeños nódulos pulmonares de aspecto indeterminado..